Informe de TC de tórax

Hallazgos:
Dolor costal inferior ictal en estudio, sospecha de disección aórtica versus neumotórax espontáneo. Hallazgos. Aorta torácica permeable y de calibre conservado, no se observa flap de disección, hematoma intramural ni cambios inflamatorios periaórticos. Placas de ateroma parcialmente calcificadas en aorta y origen de los troncos supraaórticos. Los troncos supraaórticos y las arterias coronarias están permeables en su origen. El tronco arterial pulmonar mide 30 mm. Leve dilatación de arterias bronquiales, desde el arco aórtico y la aorta descendente proximal. Corazón de tamaño normal. Calcificaciones en el anillo mitral y en arterias coronarias, no se observa derrame pericárdico. No se observaron adenopatías mediastínicas. Material de sutura en el mediastino anterior derecho. Leve derrame pleural derecho. No se observa neumotórax. Vía aérea principal permeable, con engrosamiento difuso de las paredes bronquiales. Signos de lobectomía superior derecha. Menor calibre proximal del bronquio para el lóbulo medio. Trazas de enfisema centroacinar. Menor de densidad del parénquima, con menor calibre de la estructuras vasculares en el lóbulo medio. No se observa focos de condensación ni nódulos de carácter sospechoso. Nódulo calcificado en el lóbulo superior izquierdo, benigno. Sin lesiones óseas de carácter agresivo. Costilla cervical bilateral.

Impresión diagnóstica:
Leve derrame pleural derecho. Ateromatosis aortocoronaria. Leve enfisema pulmonar.